DESCRIPCIÓN DE HALLAZGOS: Traquea y bronquios permeables y de calibre normal. No se observan nódulos pulmonares. Pequeño Granuloma calcificado en el lóbulo inferior izquierdo. Opacidades de aspecto hipoventilatorio basal posterior derecho. Grandes vasos de configuración y calibre conservado. Placas de ateroma calcificada en la aorta. Corazón de tamaño normal. No se observan linfonodos hiliares o mediastínicos aumentados de tamaño.
IMPRESIÓN: Examen sin hallazgos significativos.